Informe de TC de tórax
Hallazgos: Árbol traqueo-bronquial principal permeable. No se identifican focos de condensación. La opacidad nodular pulmonar subpleural del segmento basal posterior del LID biopsiada, se aprecia de menor tamaño respecto a estudio previo, mide 25 mm y previamente 28 mm (imagen 205). Imágenes lineales retráctiles en ambos lóbulos superiores asociado a bronquiectasias cilíndricas y nódulos pulmonares sólidos calcificados de distintos tamaños, que determinan disminución del volumen pulmonar, sin cambios. Opacidades lineales subpleurales, de predominio en lóbulos inferiores, sin variaciones significativas. Moderado enfisema centrolobulillar y paraseptal bilateral, mayor hacia los lóbulos superiores, sin cambios. Leve engrosamiento pleural, mayor a derecha, sin evidencia de placas pleurales. Corazón de tamaño normal. No se observa derrame pericárdico Grandes vasos mediastínicos de calibre normal. No se observa linfonodos mediastínicos aumentados de tamaño. Esqueleto torácico sin lesiones traumáticas ni destructivas. Resto sin cambios.
Impresión: Hallazgos descritos con aspecto de una asbestosis pleuroparenquimatosa. Lesión nodular del lóbulo inferior derecho compatible con atelectasia redonda, sin cambios significativos. Cambios de aspecto secuelar pulmonar en lóbulos superiores, sin cambios. Moderado enfisema pulmonar.